INFORME DE TC DE TÓRAX

HALLAZGOS:
Tráquea y bronquios principales permeables, de calibre normal. Ha aparecido un nódulo subsólido de 3 mm en el segmento posterior del lóbulo superior derecho (imagen 111). No se observa condensación, derrame pleural ni neumotórax. No se observa linfonodos mediastínicos mayores de 10 mm. Corazón de tamaño normal. Sin derrame pericárdico. Grandes vasos mediastínicos de trayecto y calibre normal. Esqueleto torácico sin lesiones infiltrativas ni traumáticas evidentes. Reservorio de quimioterapia en región pectoral derecha con extremo distal en la aurícula derecha. Permanecen de similar tamaño los nódulos tiroideos bilaterales.

IMPRESIÓN:
Pequeño nódulo subsólido del lóbulo superior derecho, de reciente aparición, inespecífico, posiblemente de origen inflamatorio. Resto del estudio sin cambios significativos.